Tomografía computada de tórax
Descripción de hallazgos: Adecuado contraste de la arteria pulmonar y sus ramas, no se identificaron trombos. Tronco arterial pulmonar de calibre normal. Corazón de tamaño normal, no se observa derrame pericárdico. Stent en arteria coronaria DA y calcificaciones coronarias. Aorta permeable de calibre normal, con placas de ateroma calcificadas y no calcificadas parietales. No se observa derrame pleural ni adenopatías. Tiroides aumentada de tamaño, con nódulos hipodensos bilaterales. Vía aérea principal permeable. No se observa focos de condensación ni nódulos pulmonares. Bandas atelectásicas bibasales. Pequeños focos periféricos de vidrio esmerilado en las regiones posteriores de los lóbulos superiores y en el segmento anterior del lóbulo superior izquierdo. Pequeño quiste pulmonar de 7 mm en el segmento apicoposterior de lóbulo superior izquierdo, inespecífico. Sin lesiones óseas de carácter agresivo. Pequeña lesión focal hepática hipodensa central de aspecto quístico.
Impresión: Sin evidencias de tromboembolismo pulmonar. Ateromatosis aortocoronaria. Bocio nodular. Pequeños focos de vidrio esmerilado periféricos en los lóbulos superiores, inespecíficos, pudieran ser de origen inflamatorio.